Hallazgos:
Árbol traqueo bronquial principal permeable. Con el examen se confirma compromiso difuso, caracterizado por un fino patrón reticular intralobulillar de distribución preferente basal, cortical y no asociada a áreas de panalización. Hay algunas bronquioloectasias por tracción en esta misma distribución. No se observa derrame pleural ni pericárdico. No hay adenopatías mediastínicas. Aorta torácica con moderada ateromatosis del arco. Corazón de tamaño normal. No observo derrame pericárdico.

Impresión:
Enfermedad pulmonar difusa con elementos de fibrosis, el patrón tomográfico es compatible con neumonia intersticial no específica (NSIP).